INFORME DE TC DE TÓRAX

HALLAZGOS:
Árbol traqueo-bronquial principal permeable. Pequeñas áreas con atenuación en vidrio esmerilado en segmento basal anterior del LID, no presentes en estudio previo. Pequeños nódulos pulmonares bilaterales menores de 4mm y formación quistica de 10 mm en el segmento anterior del LSI, sin cambios. Reservorio de quimioterapia izquierdo con extremo distal del catéter en TVBC izquierdo. Superficies pleurales y pericardio sin alteraciones. Corazón de tamaño normal. Grandes vasos mediastínicos de trayecto y calibre normales. No se observan linfonodos mediastínicos aumentados de tamaño. Esqueleto torácico sin lesiones.

IMPRESIÓN DIAGNÓSTICA:
Aparición de pequeñas áreas con atenuación en vidrio esmerilado en LID, posiblemente de naturaleza inflamatorio/infecciosa Nódulos pulmonares sin cambios. Resto del estudio sin cambios con respecto a estudio previo.